TC de tórax

Antecedentes:
Inmunosupresión. Obs neumonía.

Descripción de hallazgos:
Tráquea y bronquios permeables. No se identifican focos de condensación ni signos inflamatorios pulmonares o de la vía aérea distal. Superficies pleurales normales. Vía venosa con extremo en vena cava superior. Aorta torácica y arteria pulmonar de calibre conservado. Corazón de tamaño normal. Linfonodos mediastínicos e hiliares normales. Linfonodos cervical inferior izquierdo levemente aumentado de tamaño, mide 8 mm. Estructura ósea sin lesiones destructivas o infiltrativas.

Impresión:
Examen sin hallazgos sugerentes de un compromiso infeccioso en el tórax.